INFORME DE TC DE TÓRAX
HALLAZGOS: Árbol tráqueo-bronquial principal permeable. Grandes vasos mediastínicos de trayecto y calibre normal. Pulmones bien insuflados, con áreas en vidrio esmerilado y retículo de predominio subpleural, asociado a bronquiectasias por tracción y patrón en panal de abejas, con un gradiente apico basal, con un mayor compromiso en comparación con examen previo. No se observan imágenes de condensación. Algunas áreas de enfisema centrolobulillar, de predominio apical, estables. Nódulos pulmonares de 4 y 3 mm en los segmentos posterior y basal anterior derechos, estables. No se observa derrame pleural Superficie pleural sin alteraciones. Linfonodos mediastínicos aumentados de tamaño, el mayor de ellos paratraqueal derecho de 11 mm. Corazón de tamaño normal. Esqueleto torácico sin lesiones. Nódulo suprarrenal izquierdo de 25 mm, bien definido, con atenuación de 3UH, compatible con adenoma suprarrenal, estable.
IMPRESIÓN: Enfermedad pulmonar difusa fibrosa, patrón de posible UIP, con progresión respecto a examen previo, linfadenopatías mediastínicas en este contexto. Nódulos pulmonares de carácter inespecífico estables. Enfisema centrolobulillar apical leve. Adenoma suprarrenal izquierdo.